Hallazgos:
Cuerpo, manubrio y apéndice xifoides del esternón sin lesiones traumáticas ni destructivas. El cuerpo del esternon aparece en tres componentes aun no fusionados, el mas caudal inclinado, con lado izquierdo más alto, se estimó en 10° , asociado a incurvación y prominencia del sexto y septimo cartílagos costales derechos. Espacios retroesternal sin alteraciones. Las uniones esternocostales se observan normales. Árbol tráqueo-bronquial principal permeable. Grandes vasos mediastínicos de trayecto y calibre normal. Pulmones bien insuflados, sin sombras de condensación ni nódulos. No se observa derrame pleural. No se observa linfonodos mediastínicos aumentados de tamaño. Corazón de tamaño normal. Nódulo tiroideo derecho de 15 mm. de diámetro.

Impresión:
Tilt esternal con incurvación de cartílagos costales bajos a izquierda. Nódulo tiroideo derecho, se sugiere estudiar en forma dirigida con ultrasonido.